TC de tórax
Hallazgos: Árbol traqueo-bronquial principal permeable. No se observa imágenes de condensación. Nódulo pulmonar de 4 mm en el segmento basal lateral del lóbulo inferior izquierdo. No se observa derrame pleural ni pericárdico. Corazón de tamaño normal. Grandes vasos mediastínicos de calibre y trayecto normales. Leve ateromatosis aórtica y de vasos supraaórticos. Linfonodos retrotraqueal, paratraqueales derechos, paratraqueales izquierdos, subaórticos e hiliares bilaterales, el mayor de de hasta 9 mm de eje menor, algunos calcificados. Lesiones escleróticas espiculadas vertebrales de T6, T11 y L2, posiblemente focos de enostosis. Fractura en cuña del cuerpo vertebral de T9 sin compromiso del muro posterior. Fracturas costales anteriores izquierdas, con signos de consolidación en evolución. Pequeños nódulos hipodensos tiroideos bilaterales.
Impresión diagnóstica: Nódulo pulmonar en el lóbulo inferior izquierdo, de naturaleza indeterminada. Ateromatosis aórtica y de vasos supraaórticos. Fractura en cuña de T9 y fracturas costales izquierdas. Nódulos tiroideos.